Informe de TC de tórax
Descripción de hallazgos: Árbol tráqueo-bronquial principal permeable. Grandes vasos mediastínicos de trayecto y calibre normal. Pulmones bien insuflados, sin sombras de condensación. Enfisema centrolobulillar y paraseptal bilateral moderado de predominio en lóbulos superiores. Nódulos de 2 mm en segmentos lateral de lóbulo medio y ápicoposterior de lóbulo superior izquierdo. Nódulo de 3 mm en segmento superior de lóbulo inferior derecho. No se observa derrame pleural. No se observa linfonodos mediastínicos aumentados de tamaño. Corazón de tamaño normal.
Impresión: Enfisema pulmonar moderado. Pequeños nódulos pulmonares de naturaleza indeterminada.